Descripción de hallazgos: Árbol traqueo-bronquial principal permeable. Ambos campos pulmonares con opacidades parcheadas en vidrio esmerilado, en contexto de imágenes en espiración. Cambios de aspecto secuelar caracterizados por distorsión de la arquitectura y retracción bronquial en segmento apicoposterior del lóbulo superior izquierdo. Nódulos pulmonares en el lóbulo inferior derecho de aproximadamente 6 mm en el segmento basal lateral (imagen 197), de 7 mm en el basal anterior (imagen 190) y de 6 mm en el segmento anterior del lóbulo superior izquierdo (imagen 123). Signos de enfisema paraseptal en lóbulos superiores. Bandas atelectásicas en las bases de ambos campos pulmonares No se identifica derrame pleural ni pericárdico. Corazón de tamaño normal. Grandes vasos mediastínicos de trayecto y calibre normales. Ateromatosis calcificada aórtica y arteria coronaria izquierda. No se identifican adenopatías mediastínicas. Aumento del tamaño de la glándula tiroides, a expensas del lóbulo derecho Esqueleto torácico sin lesiones óseas destructivas.
Impresión: Cambios de aspecto secuelar en el lóbulo superior izquierdo. Nódulos pulmonares bilaterales, de naturaleza indeterminada.. Signos de enfisema pulmonar bilateral Ateromatosis calcificada aórtica y arterias coronarias Aumento de la mañana glándula tiroides. Sugiere el estudio dirigido.